TC de tórax
Antecedentes: Deterioro cognitivo progresivo. Enfermedad pulmonar crónica descompensada. Sospecha de enfermedad pulmonar difusa.
Hallazgos: Artefactos de movimiento e hipoinsuflación. Vía aérea central principal permeable. Engrosamiento difuso de los bronquios. Algunas secreciones en tráquea distal. Dilataciones bronquiales y bronquiolectasias en segmento posterior de lóbulo superior derecho y língula, asociadas a bandas atelectásicas. Imagen de condensación y relleno alveolar en el segmento basal posterior del lóbulo inferior derecho. Nódulo pulmonar sólido e irregular en el segmento posterior del lóbulo superior derecho en relación a cruce de estructuras broncovasculares y asociado a bandas retractiles parenquimatosas, que mide hasta 9 mm. Enfisema pulmonar centroacinar confluente de predominio en lóbulos superiores y segmentos superiores de ambos lóbulos inferiores. Leve enfisema paraseptal. Bullas apicales derechas de hasta 18 mm. Pericardio fino, sin derrame. Derrame pleural bilateral laminar, con atelectasias subsegmentarias bibasales. Corazón de tamaño normal. Extensas calcificaciones en vasos coronarios. Tronco de la arteria pulmonar dilatado, mide 32 mm. Aorta torácica de calibre normal, con numerosas placas parietales calcificadas. Troncos supraaórticos de configuración habitual, también muestran placas parietales calcificadas. No identifico linfonodos mediastínicos mayores de 10mm. Esqueleto torácico sin lesiones agresivas. Dispositivo de marcapasos con electrodo único cuyo extremo distal se ubica en ventrículo derecho. Pequeña hernia hiatal por deslizamiento.
Impresión diagnóstica: Imagen de condensación en segmento basal posterior del lóbulo inferior derecho, impresiona de origen inflamatorio infeccioso. Nódulo pulmonar en lóbulo superior derecho, de naturaleza indeterminada. Se sugiere controlar. Enfisema pulmonar. Derrame pleural laminar bilateral. Ateromatosis aorto coronaria y de vasos supraaórticos. Dilatación del tronco pulmonar, que puede reflejar hipertensión pulmonar. Pequeña hernia hiatal.